Tomografía computada de tórax
Descripción de hallazgos: Se logra adecuado contraste a nivel de arteria pulmonar y ramas segmentarias. No se observan defectos de llene sugerentes de trombos. Arteria pulmonar a nivel de la bifurcación de calibre normal alto, mide 30 mm. Corazón difusamente aumentado de tamaño, sin desviación de septo y con relación VD/VI menor a 1. Dispositivo DAI en pared torácica izquierda, con dos electrodos con extremo distal en aurícula y ventrículo derecho, coils en vena cava superior y región apical de VD. Árbol tráqueo-bronquial principal permeable. Secreciones mucosas traquiales. Focos de relleno alveolar en lóbulo inferior derecho y algunos en segmentos basal posterior y lateral del LII. Discreto engrosamiento liso de los septos interlobulillares. Derrame pleural moderado bilateral, sin signos de tabicación. Grandes vasos mediastínicos de trayecto y calibre normal. Calcificaciones en aorta, coronarias y vasos supraaórticos. Stents de en rama DA y circunfleja. No se observa nódulos mayores de 3 mm. No se observa linfonodos mediastínicos aumentados de tamaño. Esqueleto óseo sin lesiones.
Impresión: Examen negativo para tromboembolismo pulmonar. Focos de condensación en lóbulo inferior derecho y segmentos basales del lóbulo inferior izquierdo, consistente con focos neumónicos. Derrame pleural moderado bilateral. Algunos signos de edema intersticial. Cardiopatía coronaria. Ateromatosis aorto-coronaria y vasos supraaórticos.